Tomografía computada de tórax
Hallazgos: Persiste sin cambios significativos el engrosamiento parietal concéntrico que compromete la aorta ascendente en su porción distal, el arco, el origen de los troncos supraaórticos y la aorta descendente, con algunas calcificaciones parietales, principalmente en la raíz aórtica. En los troncos supraaórticos el mayor compromiso está a nivel del origen de la AC común izquierda, pero ha permanecido estable. También persiste el compromiso de las ramas de la arteria pulmonar para el lóbulo inferior derecho. El flujo hacia las venas pulmonares derechas está enlentecido y el lóbulo inferior derecho recibe aporte de colaterales sistémicas arteriales desde arterias bronquiales, tronco celíaco y arteria frénica. Aorta ascendente de calibre en rango alto, mide 39 mm. Leve dilatación de arterias bronquiales. No se observa adenopatías mediastínicas. Corazón de tamaño conservado, sin derrame pericárdico. Vía aérea principal permeable. Persiste engrosamiento septal y algunas bandas retráctiles en el lóbulo inferior derecho. No se identifica focos de condensación. Pequeño nódulo pulmonar de 4 mm en el segmento basal lateral del lóbulo inferior derecho (imagen 176), no presente en examen previo. Esqueleto torácico sin lesiones destructivas.
Impresión diagnóstica: Control de enfermedad de Takayasu, con estabilidad del compromiso de grandes vasos del mediastino y sin cambios significativos.